TC de tórax

Hallazgos:
Árbol traqueobronquial principal permeable. No se identifican imágenes de condensación ni nódulos pulmonares de aspecto sospechoso. Grandes vasos mediastínicos de calibre y trayecto conservados. Corazón de tamaño normal. Pericardio fino, sin derrame. No se observa derrame pleural. No se identifican linfonodos mediastínicos mayores de 10mm. Linfonodos axilares bilaterales prominentes, que miden hasta 20 mm en su eje axial de mayor, aunque conservan su hilio graso habitual. Esqueleto torácico sin lesiones de aspecto agresivo. Pequeño nódulo tiroideo izquierdo de 7 mm.

Impresión:
Nódulo tiroideo izquierdo. Linfonodos axilares bilaterales prominentes.